TOMOGRAFÍA COMPUTADA DE TÓRAX
HALLAZGOS: Árbol traqueo bronquial principal permeable. Enfisema paraseptal apical bilateral con presencia de algunas bulas, de predominio a derecha, sin cambios. Nódulo calcificado de 4 mm en el segmento apicoposterior del LSI, benigno. Nódulo sólido en el segmento basal posterior del LII que impresiona aumentado de tamaño respecto a examen previo, actualmente mide 6 mm (medía 4 mm). Otros nódulos (3) en segmento apical del LSD y basal lateral del LII de hasta 6 mm, dos de ellos cavitados, sin cambios. Superficies pleurales y pericardio sin alteraciones. Corazón de tamaño normal. Calcificaciones coronarias. La raíz de la aorta mide 29 mm, presentando placas ateromatosas calcificadas a nivel de cayado. El tronco de la arteria pulmonar mide 22 mm. Como variante anatómica se identifica vena cava izquierda persistente, que drena en el seno coronario y que e encuentra permeable. Vena innominada presente y permeable. Vena cava superior derecha permeable. Reservorio con catéter subclavio izquierdo con su extremo distal en vena cava superior derecha, presenta una imagen hipodensa en el extremo distal sugerente de trombo. No se observan linfonodos mediastínicos aumentados de tamaño. Nódulo tiroideo en lóbulo derecho de 13 mm.
IMPRESIÓN: Nódulos pulmonares bilaterales, el del segmento basal posterior del LII de mayor tamaño que en examen previo. Posible trombo en extremo de catéter de quimioterapia. Vena cava superior izquierda persistente. Ateromatosis aórtica Nódulo tiroideo derecho.